Informe de TC de tórax

Descripción de hallazgos:
Examen técnicamente limitado por artefacto de movimiento respiratorio. Vía aérea principal permeable, de calibre conservado. Opacidades en vidrio esmerilado de predominio en ambos lóbulos inferiores en las áreas declives. Engrosamiento septal y del intersticio peribroncovascular, asociado a engrosamiento cisural, que impresiona en el contexto de edema pulmonar. Fenómenos atelectásicos bibasales, asociado a la presencia de condensación en lóbulo inferior izquierdo. No se observan nódulos pulmonares sospechosos. Dilatación del tronco de la arteria pulmonar, mide 32 mm de diámetro. La aorta ascendente mide 33 mm. La aorta descendente está elongada y presenta una dilatación aneurismática sacular parcialmente trombosado en su porción más distal, que mide 53 mm de longitud. El diámetro máximo es de 45 m. Ateromatosis mixta de la aorta y de los troncos supraaórticos. Aparente aumento de tamaño del VD. Calcificaciones válvula aórtica y válvula mitral. Pericardio sin alteraciones. No se observan linfonodos mediastínicos aumentados de tamaño. Aumento del número de linfonodos cervicales profundos izquierdos, pero de tamaño conservado. No se identifica derrame pleural. La tiroides presenta múltiples nódulos de hasta 8 mm en el lóbulo izquierdo. Catéter venoso central yugular izquierdo con su extremo distal en la vena braquicefálica izquierda. Fractura parcial por aplastamiento de la vértebra T12. No se identifican lesiones óseas destructivas en el esqueleto torácico.

Impresión diagnóstica:
Fenómenos atelectásicos bi basales asociado a foco de condensación basal izquierdo. Compromiso intersticial axial y periférico, en el contexto de edema pulmonar. Dilatación de la arteria pulmonar con aparente aumento de tamaño del VD. Aorta torácica elongada, con un aneurisma sacular parcialmente trombosado, según lo descrito. Ateromatosis de la aorta y troncos supraaórticos.